Tomografía computada de tórax
Hallazgos: Se obtiene adecuado contraste a nivel de arteria pulmonar y sus ramas principales. No se identifican defectos de llene endoluminales sugerentes de tromboembolismo pulmonar actual. El diámetro de la arteria pulmonar es de 23 mm. La relación ventrículo derecho - ventrículo izquierdo es menor a 1. Aorta torácica y troncos arteriales supraaórticos de diámetros y configuración normal. Pequeñas calcificaciones parietales a nivel del arco aórtico. Tráquea y bronquios principales permeables. Extensas áreas de parénquima pulmonar con vidrio esmerilado, asociado a la presencia de múltiples imágenes quísticas pulmonares bilaterales las mayores de hasta 2.5 cm. No hay imágenes de derrame pleural ni neumotórax. Silueta cardíaca de tamaño normal, sin signos de derrame pericárdico.
Impresión: Examen sin evidencias actuales de tromboembolismo pulmonar. Las lesiones descritas en relación a parénquima pulmonar son compatibles con neumonia por Pneumocystis jiroveci.